TOMOGRAFÍA COMPUTADA DE TÓRAX
HALLAZGOS: Tráquea y bronquios principales permeables, de calibre conservado. Nódulos pulmonares menores de 5 mm sin cambios respecto a examen previo. No se observan nuevos nódulos. No se observan focos de condensación. Grandes vasos de calibre conservado. El tronco de la arteria pulmonar mide entre 24 mm, la aorta descendente 25 mm. y la aorta descendente 19 mm. No se observa derrame pleural. Corazón levemente aumentado de tamaño. Pericardio sin alteraciones. No se observa linfonodos mediastínicos, hiliares ni parietales aumentados de tamaño.
IMPRESIÓN: Control de nódulos pulmonares, sin cambios.